TC de tórax

Descripción de hallazgos:
Árbol tráqueo-bronquial principal permeable. Grandes vasos mediastínicos de trayecto y calibre normal. Ateromatosis calcificada de la aorta. Pulmones bien insuflados, sin imágenes de condensación. Extenso enfisema paraseptal y centrolobulillar, de predominio en lobulos superiores y segmentos posteriores de ambos pulmones. Nódulo calcificado de 3,7 mm en el segmento apicoposterior del LSI. Nódulos pulmonares bilaterales menores de 3 mm. No se observa derrame pleural. No se observa linfonodos mediastínicos aumentados de tamaño. Corazón de tamaño normal.

Impresión:
Control Ca de colon sin signos de diseminación secundaria intratoracica. Enfisema paraseptal y centrolobulillar sin cambios respecto a examen previo. Nódulo calcificado en el LSI. Pequeños nódulos pulmonares bilaterales de naturaleza indeterminada. Ateromatosis aortica.